Informe de TC de tórax
Hallazgos: Se observan densidades reticulares intralobulillares de distribución cortical en ambos pulmones. No se observa aumento en extensión del compromiso con respecto a TAC previo, sin embargo se aprecia disminución de volumen del parénquima pulmonar comprometido apareciendo además aumento de las bronquiolectasias por tracción lo que indica progresión del fenómeno de fibrosis. Este es particularmente notorio en la cortical de los lóbulos inferiores. No se han agregado otras alteraciones. El árbol tráqueo bronquial principal se observa permeable. Se observa linfonodos mediastínicos discretamente aumentados de tamaño sin cambios significativos con respecto a TAC previo. Cámaras cardiacas de tamaño normal. El tronco de la arteria pulmonar se observa de calibre dentro de rangos normales. No se observa derrame pleural.
Impresión: Enfermedad pulmonar difusa, compatible con NISP. En relación a primer control se observa estabilización del compromiso pulmonar en el grado de extensión, con progresión de los signos de fibrosis.